Informe de TC de tórax
Hallazgos: Artefacto de movimiento respiratorio que limita la evaluación. En estas condiciones se identifica: Se logra buena opacificación de la arteria pulmonar y sus ramas segmentarias. No se observan defectos de llene compatibles con trombos evidentes. Tronco de la arteria pulmonar de 25 mm de diámetro. Corazón moderadamente aumentado de tamaño con crecimiento de aurícula izquierda, sin cambios. Se mantiene relación VD/VI < 1. Calcificación moderada de la válvula aórtica. No se observa derrame pericárdico. Placas de ateroma mixtas en el arco aórtico y aorta descendente. Persisten adenopatías paratraqueales superiores e inferiores, subcarinales, en ambos hilios, en ambas axilas y en regiones supraclaviculares, sin cambios. No se observa derrame pleural. Árbol traqueo-bronquial principal permeable. Persisten atelectasias subsegmentarias en ambos lóbulos inferiores. No se observan focos de condensación. Catéter vascular en región pectoral izquierda, con extremo distal aparentemente extraluminal, asociado a burbujas aéreas adyacentes.
Impresión diagnóstica: Examen sin evidencias de tromboembolismo pulmonar, en este estudio técnicamente limitado por artefacto de movimiento respiratorio. Catéter vascular en región pectoral izquierda, con extremo distal aparentemente extraluminal. Resto del examen sin cambios significativos respecto a estudio del 15-09-2015.